TOMOGRAFÍA COMPUTADA DE TÓRAX
HALLAZGOS: Examen técnicamente adecuado, con buena opacificación de la arteria pulmonar y sus ramas. No se observan defectos de llene en el árbol arterial pulmonar compatibles con trombos agudos. Se identifica algunos defectos de llene lineales en las ramas segmentarias bilaterales para los lóbulos inferiores y en rama segmento anterior del lóbulo superior izquierdo en localizaciones de TEP antiguo. Tronco de la arteria pulmonar de 26 mm de diámetro. Cámaras cardiacas de tamaño conservado, con relación VD/VI < 1. Grandes vasos mediastínicos sin alteraciones. No se observa linfonodos mediastínicos aumentados de tamaño. Superficies pleurales y pericardio sin alteraciones. Árbol traqueo-bronquial principal permeable. Pulmones sin imágenes de condensación ni nódulos mayores de 5 mm. Esqueleto torácico sin lesiones destructivas ni infiltrativas evidentes.
IMPRESIÓN: Examen sin evidencias de tromboembolismo pulmonar agudo. Pequeños defectos de llene bilaterales, compatibles con tromboembolismo pulmonar crónico.